HALLAZGOS:
Árbol tráqueo-bronquial principal permeable. No observo nódulos pulmonares mayores de 4 mm. Algunas opacidades tenues en vidrio esmerilado en los lóbulos inferiores y en banda superficie que determinan cierta retracción de la pleura y del parénquima adyacente, con leve incurvación de las estructuras broncovasculares, de menor cuantía y densidad que en examen previo. Catéter de reservorio subcutáneo pectoral izquierdo con su extremo distal en vena cava superior. No se observa derrame pleural. Corazón de tamaño normal. Grandes vasos mediastínicos de trayecto y calibre normal. No se observa linfonodos mediastínicos aumentados de tamaño. Presencia de tejido tímico en mediastino anterior. No se observa lesiones óseas traumáticas ni destructivas.

IMPRESIÓN:
Sin evidencias de diseminación neoplásica en el tórax. Opacidades alveolares de aspecto residual en los lóbulos inferiores, en disminución.